Hallazgos:
Vía aérea principal permeable. No se observa focos de condensación. Los nódulos cisurales del lóbulo superior izquierdo e inferior izquierdo no presentan cambios. No se observan otros nódulos mayores a 2 mm. La imagen quística del lóbulo superior izquierdo, sin cambios. No se observa derrame pleural ni pericárdico. Grandes vasos mediastínicos de calibre conservado. El tronco de la arteria pulmonar mide 24 mm, la aorta ascendente 36 mm y la aorta descendente 28 mm. Corazón de tamaño normal. Linfonodos mediastínicos de tamaño conservado. Esqueleto torácico sin lesiones destructivas.

Impresión diagnóstica:
Nódulos pulmonares izquierdos de aspecto benigno, sin cambios.